Tomografía computada de tórax
Hallazgos: Aorta torácica permeable. No se observa hematomas intramurales, flap de disección ni cambios inflamatorios perivasculares. Válvula aórtica tricúspide con esclerosis cálcica e índice de calcio de 1882 UA. Las medidas de la raíz aórtica son: anillo valvular aórtico de 24 x 20 mm, seno de Valsalva 30 x 31 x 32 mm, unión sinotubular de 28 x 30 mm. Aorta torácica ascendente en su porción tubular de 34 mm, no hay ateromatosis cálcica significativa. Origen de las arterias coronarias normales, presentan calcificaciones. Adecuado origen de troncos supraaórticos, tronco celíaco, arteria mesentérica superior y arterias renales, con ateromatosis cálcica que no determina estenosis significativa. Arterias subclavias y mamarias permeables. Aorta torácica descendente elongada, de calibre conservado con placas de ateroma parcialmente calcificadas, algunas hipodensas de superficie ulcerada. Arteria pulmonar dilatada de 39 mm, al igual que sus ramas principales, que hacia la periferia sufren amputación brusca. Corazón aumentado de tamaño, con hipertrofia biventricular. Calcificaciones del anillo valvular mitral. No se identifica adenopatías en mediastino. Tráquea y bronquios principales permeables, con secreciones en el lumen de la tráquea proximal. Bandas atelectásicas bibasales. No se identifica áreas de condensación ni nódulos de carácter sospechoso. Nódulo calcificado basal izquierdo, benigno. Pericardio de grosor normal. No hay evidencias de derrame pleural. No se identifica lesiones óseas destructivas. Incurvación escoliótica dextroconvexa de la columna dorsolumbar. Pequeña hernia hiatal por deslizamiento. Quistes de aspecto simple exofíticos renales bilaterales, el mayor izquierdo de 60 mm.
Impresión diagnóstica: Signos de hipertensión pulmonar. Cardiomegalia e hipertrofia ventricular. Ateromatosis aortocoronaria.